Hallazgos:
Árbol traqueo-bronquial principal permeable. Cambios postquirúrgicos pulmonares apicales derechos. No se observa imágenes de condensación. Bulas apicales de hasta 14 mm a derecha y leve enfisema paraseptal, sin cambios. Dos pequeños nódulos pulmonares del lóbulo superior derecho y del lóbulo medio, menores de 4 mm y sin cambios con respecto a exámenes de 2018 y 2014 disponibles, probablemente benignos. No se observa nódulos de aspecto sospechoso ni han aparecido nuevos nódulos pulmonares. Superficies pleurales y pericárdica sin alteraciones. Corazón de tamaño normal, con adecuada relación del VD / VI. Tronco de la arteria pulmonar de calibre normal, mide 19 mm. No se identifican defectos de llene en el árbol arterial pulmonar compatibles con trombos. Aorta torácica de calibre normal en todos sus segmentos, con placas ateromatosas mixtas en el arco y segmento descendente. Troncos vasculares supraaórticos permeables y de calibre normal. Como variante de la carótida común izquierda que nace del tronco arterioso braquiocefálico derecho. Linfonodos mediastínicos e hiliares de tamaño normal. Esqueleto torácico sin lesiones agresivas evidentes. Pequeño nódulo tiroideo hipodenso izquierdo de 5 mm.

Impresión:
Pequeños nódulos pulmonares derechos sin cambios. Su estabilidad respecto a estudios previos, sugieren benignidad. Ateromatosis aórtica. Mínimo enfisema paraseptal. Pequeño nódulo tiroideo izquierdo.